HALLAZGOS:
Árbol traqueo-bronquial principal permeable. Dilatación cilíndrica de bronquios distales del lóbulo medio y língula. Ha desaparecido el foco de condensación basal izquierdo visualizado en examen previo. Atelectasias subsegmentarias basal posterior y basal antero-medial del lóbulo inferior izquierdo. Nódulos sólidos adosados a pleura en el lóbulo inferior izquierdo, de 5 mm en el segmento superior (imagen 108), de 6 mm en el segmento basal posterior (imagen 209), y de 4 mm en el segmento basal anteromedial (imagen 259), con aspecto sugerente de linfonodos intrapulmonares. Superficies pleurales y pericardio sin alteraciones. Corazón de tamaño normal. Calcificaciones coronarias. Grandes vasos mediastínicos de trayecto y calibre normales. Ateromatosis cálcica aórtica. No se observan linfonodos mediastínicos aumentados de tamaño. Esqueleto torácico sin lesiones traumáticas ni infiltrativas evidentes. Incidentalmente se observan dos lesiones hepáticas de aspecto quístico, de hasta 15 mm y un quiste renal derecho de hasta 31 mm.

IMPRESIÓN DIAGNÓSTICA:
Resolución de la opacidad parenquimatosa del lóbulo inferior izquierdo. Bronquiectasias del lóbulo medio y língula. Nódulos pulmonares, con características morfológicas sugerentes de nódulos benignos. Ateromatosis cálcica aorto-coronaria. Quistes hepáticos y renal derecho.